TOMOGRAFÍA COMPUTADA DE TÓRAX
DESCRIPCIÓN DE HALLAZGOS: Atelectasia completa, cicatricial del lóbulo superior derecho asociado a cavidades en el parénquima que conectan con el árbol bronquial que corresponden a verdaderas cavernas o bronquiectasias quísticas. Bronquiectasias en el lóbulo medio asociado a opacidades lineales de aspecto cicatricial e impactación mucosa de la vía aérea distal. En el lóbulo inferior derecho también se observan las opacidades lineales en el parénquima y dilatación bronquial, de aspecto secuelar. Enfisema centrolobulillar en ambos pulmones. En el pulmón izquierdo se observa condensación periférica que compromete el segmento superior del lóbulo inferior izquierdo y subsegmento posterior del lóbulo superior, asociado a disminución de volumen. Al correlacionar con estudios previos esta opacidad de condensación estaba presente en el año 2006, lo que sugiere algún grado de organización de esta condensación. Dilatación bronquial en lóbulo inferior izquierdo. Leve derrame pleural izquierdo con engrosamiento pleural difuso. Densas calcificaciones pleurales en el hemitórax derecho. Desviación del mediastino al lado derecho secundario a la atelectasia descrita. Ateromatosis aórtica. Gruesas calcificaciones en el anillo valvular aórtico. Aumento del diámetro del tronco de la arteria pulmonar (3.2 cm.). No se observan linfonodos mediastínicos mayores de 10 mm. de diámetro. Quistes hepáticos, el mayor de ellos de 2.2 cm.
IMPRESIÓN: Los hallazgos observados en el parénquima pulmonar y las pleuras son compatibles con secuelas de tuberculosis. Atelectasia cicatricial del lóbulo superior derecho. Bronquiectasias derechas. Condensación en el pulmón izquierdo que puede corresponder a una condensación con cierto grado de organización, ya que estaba presente en examen desde el año 2006. Enfisema pulmonar. Con este método no es posible descartar actividad TBC.